Informe de TC de tórax
Descripción de hallazgos: Árbol traqueo-bronquial principal permeable. Nódulos pulmonares bilaterales no cavitados, rodeados de vidrio esmerilado, sin cambios con respecto estudio previo. Foco de condensación lingular, de leve menor tamaño con respecto estudio previo. Diminución del engrosamiento intersticial y de las áreas en vidrio esmerilado peribroncovascular , actualmente de predominio en lóbulos superiores, mayor a derecha. Derrame pleural bilateral moderado, mayor a derecha, de leve menor cuantía. Atelectasia en los segmentos basales en ambos lóbulos inferiores. Menor calibre de la vena yugular interna derecha, posiblemente secuela de trombosis. Restantes vasos del mediastino de calibre normal y permeables. Fina imagen lineal hipodensa en el lumen de la vena yugular interna izquierda, que puede corresponder a artefacto de flujo o pequeño trombo no obstructivo. Corazón de tamaño normal. Leve a moderado derrame pericárdico. No se identifica linfonodos mediastínicos aumentados de tamaño. Linfonodos hiliares derechos hasta 10 mm. No se observa lesiones óseas de aspecto agresivo. Catéter central derecho con extremo distal en vena cava superior.
Impresión diagnóstica: Nódulos pulmonares bilaterales sin variación respecto estudio previo, concordantes con diagnóstico de referencia. Foco de condensación lingular de leve menor tamaño. Disminución de los signos de congestión pulmonar. Leve a moderado derrame pericárdico. Adenopatías hiliares derechas, sin variaciones. Moderado derrame pleural bilateral.